Informe de TC de tórax
Descripción de hallazgos: Árbol tráqueo-bronquial principal permeable. Grandes vasos mediastínicos de trayecto y calibre normal. Densidades en vidrio esmerilado bilaterales, periféricas y basales, de predominio en los lóbulos inferiores asociado a escasa opacidades reticulares y algunas imágenes pequeñas imágenes de aspecto quístico, de hasta 4 mm. No se observan nódulos pulmonares sospechosos. No se identifica derrame pleural ni pericárdico. No se identifican adenopatías mediastínicas. Pequeñas adenopatías hiliares bilaterales. Corazón de tamaño normal. No se observan lesiones óseas torácicas destructivas.
Impresión: Signos de enfermedad pulmonar intersticial difusa sin elementos de fibrosis, con patrón predominante en vidrio esmerilado. El diagnóstico diferencial incluye Neumonia descamativa en relación a hábito tabáquico vs. Neumonia intersticial inespecífica (en este último caso considerar enfermedad pulmonar asociada a enfermedad del tejido conectivo).